HALLAZGOS: Vía aérea principal permeable. Pulmones sin imágenes de condensación ni nódulos. Enfisema paraseptal y centrolobulillar leve. Superficies pleurales y pericardio sin alteraciones. Corazón de tamaño normal. Grandes vasos mediastínicos de calibre y trayecto normales. Ateromatosis parcialmente calcificada aórtica, coronaria y de troncos supraaórticos, con placas de superficie irregular en la aorta descendente. No se observa linfonodos mediastínicos aumentados de tamaño. Esqueleto torácico sin lesiones infiltrativas evidentes. Secuelas traumáticas costales derechas. Reservorio de quimioterapia pectoral derecho, con catéter con extremo distal en vena cava superior.
IMPRESIÓN DIAGNÓSTICA: Examen sin evidencia de diseminación secundaria en el tórax. Enfisema pulmonar. Ateromatosis aortica, coronaria y de vasos supraaórticos.